DESCRIPCIÓN DE HALLAZGOS: Vía aérea principal permeable, con algunas secreciones a nivel de la carina. Tubo traqueal a 53 mm de la carina. Focos de condensación y atelectasia en los lóbulos inferiores, mayor a derecha, de similar cuantía que en examen previo. Derrame pleural bilateral leve, algo mayor a derecha y de discreta mayor cuantía. Grandes vasos del mediastino permeables y de calibre conservado. Corazón de tamaño normal. No se observa derrame pericárdico. Tiroides heterogénea. Linfonodos mediastínicos de tamaño normal. Sonda enteral avanzada a abdomen. Catéter central derecho con extremo distal en vena braquiocefálica derecha. Aumento difuso de la densidad del tejido adiposo subcutáneo de la pared torácica compatible con edema. Esqueleto torácico sin lesiones infiltrativas.